Antecedentes: Derrame pleural con fibrosis en 1977.
Hallazgos: Tráquea y bronquios permeables. En el hemitórax izquierdo se observa una moderado engrosamiento pleural que compromete más del 50% de la superficie, extensamente calcificado y retráctil, que disminuye significativamente el volumen del hemitórax correspondiente y el parénquima pulmonar adyacente. Las calcificaciones comprometen la pleura parietal y visceral. No se observa derrame pleural. El pulmón derecho se observa hiperinsuflado en forma compensatoria y presenta algunas de quistes enfisematosos. No hay focos de condensación ni nódulos. Pulmón izquierdo disminuido significativamente de volumen, conserva su arquitectura normal, sin evidencia de condensación o nódulos. Superficie pleural derecha normal. Aorta torácica y arteria pulmonar de calibre conservado. Corazón de tamaño normal. No se observan adenopatías hiliares o mediastínicas. Estructura ósea sin lesiones destructivas o infiltrativas.
Impresión: Extenso engrosamiento parcialmente calcificado y retractil de la pleura a izquierda, con disminución de volumen del hemitórax y atelectasia pulmonar secundaria, que tiene el aspecto de secuelas de un empiema antiguo.